Tomografía computada de tórax
Descripción de hallazgos: Árbol tráqueo-bronquial principal permeable. Pulmones de estructura normal, sin imágenes de condensación. Nódulos bilaterales de hasta 7 mm de diámetro de contornos bien definidos y homogéneos. Engrosamiento septal en las regiones superiores inespecífico. Grandes vasos mediastínicos de trayecto y calibre normal. Placas de ateroma calcificadas en la pared aórtica. No se observa derrame pleural. No se observa linfonodos mediastínicos aumentados de tamaño. Corazón de tamaño normal.
Impresión: Nódulos pulmonares de naturaleza indeterminada. Aterosclerosis aórtica.